Tomografía computada de tórax

Descripción de hallazgos:
Árbol traqueo bronquial principal permeable. Tubo traqueal a 25 mm de la carina. No se observan imágenes de condensación ni nódulos. Enfisema centrolobulillar leve en ambos lóbulos superiores. Derrame pleural bilateral, mayor a izquierda, asociado a atelectasias pasivas. Pericardio sin alteraciones. Corazón de tamaño normal. Masa redondeada de partes blandas auricular izquierda de 30 x 25 mm, con base de implantación en el septo interauricular, con realce heterogéneo. Vena ácigos dilatada. Grandes vasos mediastínicos de calibre conservado. Placas ateromatosas calcificadas de pared aórtica y vasos supra aórticos. Catéter venoso yugular y subclavio derechos con extremos distales insinuados en aurícula derecha. No se observan linfonodos aumentados de tamaño en el mediastino. Fractura conminuta de la porción proximal de la clavícula izquierda, adyacente a la articulación esterno clavicular, con un área hipodensa en relación al rasgo de fractura y un borde periférico que realza con el medio de contraste. Sonda enteral avanzada al estómago.

Impresión:
Masa auricular izquierda, considerar mixoma auricular como primera posibilidad. Fractura conminuta de la región proximal de la clavícula izquierda, rodeada de un componente hipodenso con realce periférico sugerentes de colección. Enfisema pulmonar leve. Dilatación de la vena ácigos. Derrame pleural y atelectasias pasivas bilaterales.